TOMOGRAFÍA COMPUTADA DE TÓRAX
HALLAZGOS: Se logra adecuado contraste a nivel de arteria pulmonar y ramas segmentarias. No se observan defectos de llene sugerentes de trombos. Arteria pulmonar a nivel de la bifurcación de calibre normal, mide 28 mm. Cámaras cardiacas de tamaño normal, sin desviación de septo y con relación VD/VI menor a 1. Árbol tráqueo-bronquial principal permeable. Densidad difusa en vidrio esmerilado y reticular en segmentos basales posteriores, probablemente en contexto de hipoinsuflacion. Pequeño foco de condensación de aspecto a nodular en la periferia del segmento anterior del LSI. No se observa derrame pleural ni pericardico. No se observa linfonodos mediastínicos aumentados de tamaño.
IMPRESIÓN: Examen negativo para tromboembolismo pulmonar. Condensación de aspecto nodular en LSI.